Tomografía computada de tórax

Descripción de hallazgos:
Árbol tráqueo bronquial principal permeable. No se observan imágenes de condensaciones. Se observa mínima opacidad en vidrio esmerilado en el segmento basal lateral del lóbulo inferior izquierdo. Se observan al menos 8 pequeños nódulos pulmonares bilaterales de hasta 4 mm, debe es más evidente a derecha en el lóbulo inferior (imagen 117) y a izquierda en relación a la cisura mayor (imagen 97). Superficies pleurales y pericardio sin alteraciones. Corazón de tamaño. Grandes vasos mediastínicos de trayecto y calibre normales. Arteria pulmonar mide 25 mm. Tiroides aumentada de tamaño que se proyecta al mediastino, con múltiples nódulos, algunos de ellos calcificados, el mayor hipodenso de 21 mm en lóbulo izquierdo. Linfonodos hiliares bilaterales levemente aumentados de tamaño hacia los lóbulos inferiores. No se observa linfonodos mediastínicos aumentados de tamaño. Esqueleto torácico sin alteraciones.

Impresión:
Pequeños nódulos pulmonares de naturaleza indeterminada. Adenopatías hiliares. Bocio multinodular intratorácico.